Tomografía computada de tórax
Descripción de hallazgos: Árbol tráqueo-bronquial principal permeable. Grandes vasos mediastínicos de trayecto y calibre normal. Pulmones bien insuflados, sin sombras de condensación. Nódulo de 3 mm en el segmento anterior del lobulo superior. Nódulo de 3,5 mm adyacente a la cisura menor. Dos nódulos de 3,5 mm en el segmento basal lateral del lobulo inferior izquierdo. Nódulo de 3,2 mm en el segmento basal anterior del lobulo inferior derecho. No se observa derrame pleural. No se observa linfonodos mediastínicos aumentados de tamaño. Corazón de tamaño normal. Finas calcificaciones aórticas
Impresión diagnóstica: Pequeños nódulos pulmonares de naturaleza indeterminada.